TC de tórax

Hallazgos:
Traquea y bronquios permeables y de calibre normal. Parenquima pulmonar normal, sin focos de condensación ni nódulos. Superficies pleurales normales. Significativa disminución del diámetro anteroposterior del tórax con compresión del corazón. El índice de Haller es de 4.3. Grandes vasos de configuración y calibre conservados. Linfonodos mediastínicos sin alteraciones.

Impresión diagnóstica:
Pectum excavatum con índice de Haller de 4.3. Compresión cardiaca.